INFORME DE TC DE TÓRAX

HALLAZGOS:
El nódulo del lóbulo superior derecho actualmente mide 1.57 cm (media 1,7 cm).. El nódulo del segmento superior del lóbulo inferior derecho mide 0,9 cm (medía 1 cm). El nódulo del lobulo superior izquierdo mide 0,9 cm (medía 1 cm). El resto de los pequeños nódulos visualizados en ambos campos pulmonares no presentan significativas variaciones. No han aparecido otros nódulos. Grandes vasos mediastínicos de configuración y calibre conservado. Corazón de tamaño normal. No se observan linfonodos hiliares o mediastínicos aumentados de tamaño. Catéter de quimioterapia con extremo en vena cava superior.

IMPRESIÓN:
Nódulos pulmonares bilaterales , con disminución de tamaño progresiva de los dos mayores.